Tomografía computada de tórax

Antecedentes:
Neoplasia de recto. Etapificación.

Hallazgos:
Tráquea y bronquios permeables, de calibre conservado. Leve engrosamiento bronquial bilateral. No se observan focos de condensación. Leves cambios cicatriciales apicales bilaterales. Enfisema pulmonar de predominio paraseptal mayor en las regiones superiores. Se observan al menos 11 nódulos pulmonares en bilaterales, que miden entre 2 y 4 mm, de contornos bien delimitados. No se observa derrame pleural. Aorta torácica y arteria pulmonar de calibre conservado. Corazón de tamaño normal. No se observan adenopatías hiliares o mediastínicas. Esófago distendido con líquido y gas en su interior. Estructura ósea sin lesiones destructivas o infiltrativas.

Impresión:
Nódulos pulmonares bilaterales de naturaleza indeterminada. Enfisema pulmonar.